Tomografía computada de tórax
Descripción de hallazgos: Adecuada expansión de ambos campos pulmonares. El parénquima pulmonar es de densidad conservada, no observando focos de condensación, masas ni compromiso intersticial. Calcificaciones de aspecto residual en el lóbulo medio. Pequeño nódulo calcificado de 2 mm en el segmento apical del lóbulo superior derecho. No se observa derrame pleural ni neumotórax. Tráquea y bronquios principales de calibre y trayecto conservado. En el tercio superior de la tráquea se observa un divertículo a derecha de aproximadamente 18 mm con contenido mucoso en su lumen. No se observan adenopatías mediastínicas. Vasos mediastínicos de calibre y trayecto conservado. Ganglios calcificados mediastínicos e hiliares derechos. Esófago de calibre y posición habitual. Cámaras cardiacas de tamaño dentro de límites normales.
Impresión: Examen sin evidencias de neumonia. Divertículo traqueal derecho.